TC de tórax

Hallazgos:
Árbol traqueo-bronquial principal permeable. Pulmones adecuadamente insuflados. No se observan imágenes de condensación. Nódulo calcificado de 2 mm (94) en segmento posterior del lóbulo superior derecho, benigno. Superficies pleurales sin alteraciones. Pericardio fino. Corazón de tamaño normal. Grandes vasos mediastínicos de calibre conservados. Vena cava izquierda persistente como variante anatómica. Escasa calcificación parietal del arco aórtico. No se observa linfonodos mediastínicos aumentados de tamaño. Esqueleto torácico sin lesiones infiltrativas es.

Impresión:
Sin evidencia de diseminación intratorácica. Ateromatosis aórtica.